TOMOGRAFÍA COMPUTADA DE TÓRAX

DESCRIPCIÓN DE HALLAZGOS:
Árbol tráqueo-bronquial principal permeable. Escasas bullas subpleurales en el lóbulo superior derecho. Nódulo de 4 mm en el segmento superior del lóbulo inferior derecho (imagen 174) Nódulo de 4 mm en el segmento lateral del lóbulo inferior derecho (imagen 217). Opacidad lineal paracisural a izquierda de 4 mm., con las características de un linfonodo intrapulmonar (imagen 114). Los nódulos descritos no han variado con respecto tomografía previa y no se demostró otros nódulos. No se observan imágenes de condensación. No se observa derrame pleural Corazón de tamaño normal. Pericardio sin alteraciones. Grandes vasos mediastínicos de trayecto y calibre conservado. Leve ateromatosis cálcica de vasos coronarios izquierdos. No se observan adenopatías mediastínicas. Esqueleto óseo torácico sin evidencias de lesiones óseas traumáticas ni destructivas. Imagen con densidad cálcica de 14 mm de ubicación axilar izquierda, que impresiona corresponder a un linfonodo calcificado.

IMPRESIÓN:
Nódulos pulmonares, de comportamiento benigno (estables por más de 2 años). Ateromatosis cálcica de vasos coronarios.